TC DE TÓRAX
HALLAZGOS: Árbol tráqueo-bronquial principal permeable. Grandes vasos mediastínicos de trayecto y calibre normal. Áreas parchadas en vidrio esmerilado en ambos pulmones, de distribución periférica y sin gradiente cráneo caudal. Pequeñas áreas de enfisema paraseptal y centrolobulillar. Nodulo de 4,5 mm en el segmento apicoposterior del lobulo superior izquierdo. Nodulo de 3,4 mm en el segmento superior del lobulo inferior izquierdo. Nódulo de 5,7 mm en segmento basal posterior del lobulo inferior izquierdo Nódulo de 4,3 mm en segmento basal anterior del lobulo inferior derecho No se observa derrame pleural. No se observa linfonodos mediastínicos aumentados de tamaño. Corazón de tamaño normal. Aorta elongada con calcificaciones parietales Ateromatosis coronaria Espondilosis dorsal
IMPRESIÓN DIAGNÓSTICA: Enfisema pulmonar. Nódulos pulmonares de naturaleza indeterminada. Las zonas de atenuación en vidrio esmerilado pueden corresponder a áreas de neumonia descamativa (en el contexto de paciente tabáquico). Ateromatosis calcica aortica y coronaria